Descripción de hallazgos:
Árbol traqueo-bronquial principal permeable. Atelectasia completa del lóbulo inferior izquierdo y parcial del superior ipsilateral. No se observan imágenes de condensación ni nódulos mayores de 4mm. Derrame pleural severo a izquierda con desviación del mediastino hacia contralateral. No hay derrame pleural derecho. Corazón de tamaño normal. Pericardio sin alteraciones. Ateromatosis calcica aortocoronaria y de troncos supraaorticos. Grandes vasos mediastínicos de trayecto y calibre normales. No se observan linfonodos mediastínicos aumentados de tamaño. Esqueleto torácico sin lesiones traumáticas ni infiltrativas evidentes.

Impresión:
Derrame pleural masivo izquierdo. ¿Neoplásico? Atelectasia casi completa del pulmon izquierdo Ateromatosis cálcica aortocoronaria y de troncos supraaorticos.